Hallazgos: Árbol traqueo-bronquial principal permeable. Leve engrosamiento bronquial bilateral. Pulmones adecuadamente insuflados, sin imágenes de condensación. Pequeña banda atelectásica en el segmento basal medial del lóbulo inferior derecho. Pequeños nódulos sólidos pulmonares bilaterales, menores de 4 mm. Superficies pleurales y pericardio sin alteraciones. Corazón de tamaño normal. Aorta torácica trayecto y calibre normal. Aumento de calibre de la arteria pulmonar, mide 31 mm. No se observan linfonodos mediastínicos aumentados de tamaño. Tiroides de aspecto normal. Esqueleto torácico sin lesiones traumáticas ni infiltrativas evidentes. Esteatosis hepática.
Impresión: Examen sin hallazgos sugerentes enfermedad pulmonar difusa. Signos inflamatorios bronquiales. Aumento de calibre del tronco de la arteria pulmonar Pequeños nódulos sólidos pulmonares bilaterales inespecíficos. Esteatosis hepática.